HALLAZGOS: Árbol tráqueo bronquial principal permeable. Tenue enfisema pulmonar centrolobulillar. Opacidades en vidrio esmerilado en el lóbulo superior derecho, el lóbulo medio y ambos lóbulos inferiores. Opacidades lineales basales bilaterales asociado aumento atenuación en vidrio esmerilado y leve condensación en el segmento basal posterior izquierdo. No se observa panalización ni bronquiectasias por tracción. Bandas atelectásicas en lóbulo medio, língula y ambos segmentos basales posteriores. Pequeños nódulos pulmonares menores de 4 mm. Opacidad nodular en vidrio esmerilado en segmento apical del lóbulo superior derecho de 8 mm, posiblemente inflamatoria. No se observan nódulos pulmonares de carácter sospechoso. Superficies pleurales y pericardio sin alteraciones. Corazón de tamaño normal. Grandes vasos mediastínicos de trayecto y calibre conservados. Ateromatosis aorto-coronaria. No se observa linfonodos mediastínicos aumentados de tamaño. Esqueleto torácico sin lesiones traumáticas ni infiltrativas evidentes. Espondilosis dorsal. Colelitiasis como hallazgo incidental. Pequeñas calcificaciones pancreáticas.
IMPRESIÓN: Opacidades en vidrio esmerilado bilateral y algunas de relleno alveolar en la base izquierda que impresionan corresponder a imágenes residuales de su neumonía Pequeños nódulos pulmonares inespecíficos. Ateromatosis aorto coronaria.